Tomografía computada de tórax
Hallazgos: Árbol traqueo bronquial principal permeable. Extenso patrón micronodular bilateral de distribución al azar, de mayor cuantía que en estudio previo, con numerosas áreas de árbol en brote y compromiso subpleural, asociado a engrosamiento septal y pequeños focos de relleno alveolar peribroncovascular con áreas de vidrio esmerilado, especialmente en lóbulos superiores. Han aumentado los focos de relleno alveolar perihiliares derechos. Ha aparecido leve derrame pleural izquierdo, y el derrame pleural derecho ha aumentado, actualmente es de moderada cuantía y determina atelectasia de gran parte del lóbulo inferior derecho. El derrame pleural bilateral no presenta signos de complicación, con densidad líquida. La arteria pulmonar mide hasta 30mm de diámetro. Silueta cardíaca de tamaño normal. Adenopatías cervicales inferiores bilaterales, mediastínicas paratraqueales superiores derechas e inferiores bilaterales, hiliares bilaterales, subcarinales y paracardíaca derecha, la de mayor tamaño hiliar derecha de 14mm de diámetro. Varias adenopatías presentan centro hipodenso. Pequeña hernia hiatal por deslizamiento. Esqueleto torácico sin alteraciones traumáticas evidentes por este estudio. Defecto de llene en el lumen de la vena yugular interna derecha que puede corresponder a alteración por flujo o a pequeño trombo, si se estima necesario, complementar con ecotomografía Doppler cervical.
Impresión: Patrón nodular y focos de relleno alveolar bilateral, concordantes con el diagnóstico de referencia. Derrame pleural bilateral de mayor cuantía que examen previo. Adenopatías cervicales inferiores, mediastínicas e hiliares bilaterales.